Informe de TC de tórax

Antecedentes clínicos Ca de colon. Metastasectomía hepática. Se dispone de tomografía computada de agosto del 2018. Hallazgos. Tráquea y bronquios de calibre normal, permeables. No se han agregado lesiones nodulares pulmonares. Nódulo ovalado en segmento basal lateral del lóbulo inferior izquierdo de 4mm (imagen 236) que no ha variado, posiblemente corresponda a linfonodo intrapulmonar. Linfonodo subcisural del lóbulo superior derecho, sin cambios. No se han agregado áreas de condensación. Sin evidencias de derrame pleural. Corazón de tamaño normal. Arteria pulmonar de calibre normal. Ateromatosis aórtica, sin variación. Tiroides multinodular, sin cambios. Catéter reservorio derecho con extremo distal en vena cava superior. No se han agregado adenopatías en mediastino. Pequeña hernia hiatal por deslizamiento No se han agregado lesiones óseas. Calcificaciones puntiformes mamaria bilaterales. Pequeño nódulo de 11 mm en el cuadrante inferomedial de la mama izquierda.

Impresión:
Sin evidencia de diseminación secundaria y sin variación respecto del control previo.